Informe de TC de tórax

Descripción de hallazgos:
No se observan defectos de llene en el árbol arterial pulmonar compatibles con trombos. Tronco de la arteria pulmonar de 22 mm de diámetro. Aorta ascendente mide 33 mm. Cámaras cardiacas de tamaño conservado, con relación VD/VI < 1. Grandes vasos mediastínicos sin alteraciones. Catéter venoso yugular derecho con su extremo distal en vena cava. Placas de ateroma en cayado a´prtico, algunas de ellas calcificadas. No se observan linfonodos mediastínicos aumentados de tamaño. Árbol traqueo-bronquial principal permeable, con presencia de calcificaciones de los cartílagos de bronquios principales y segmentarios. Pulmones adecuadamente insuflados, sin focos de condensación. Tenues áreas de vidrio esmerilado bilaterales, inespecíficas. Nódulo de 2 mm en el segmento lateral del LM, sin valor patológico. Derrame pleural bilateral, moderado a derecha y leve a izquierda, con atelectasias pasivas parciales en ambos lóbulos inferiores. Leve derrame pericardico. Esqueleto torácico sin lesiones traumáticas ni infiltrativas evidentes. Cambios post-quirúrgicos en hemi abdomen derecho expresados en resección de los segmentos VI-VII hepáticos, nefrectomia total y suprarrenalectomia derecha, con presencia de extremo distal de tubo de drenaje adyacente al espacio de Morrison. Leve neumoperitoneo, que puede estar en contexto de post-operatorio reciente.

Impresión:
Examen sin evidencias de tromboembolismo pulmonar. Derrame pleural bilateral, mayor a derecha. Leve derrame pericárdico.